TOMOGRAFÍA COMPUTADA DE TÓRAX

ANTECEDENTES CLÍNICOS:
TVP de reciente diagnóstico, dolor torácico, sospecha de tromboembolismo pulmonar.

HALLAZGOS:
Adecuado contraste de la arteria pulmonar y sus ramas. No se observa defectos de llene sugerentes de trombos. Tronco arterial pulmonar de calibre normal. Corazón de tamaño normal, con adecuada relación entre las cámaras. No se observa derrame pericárdico. Clips de revascularización miocárdica. Aorta torácica de calibre normal. Tiroides algo aumentada de tamaño. No se observa adenopatías mediastínicas. Pequeña adenopatía hiliar derecha de 8 mm. No se observa derrame pleural ni neumotórax. Vía aérea principal permeable. No se observa focos de condensación. Pequeños nódulos pulmonares en língula y lóbulo inferior izquierdo, el mayor sólido de 6 mm en el segmento basal lateral del lóbulo inferior izquierdo. Bandas atelectásicas bibasales y algunas opacidades en vidrio esmerilado subpleurales en lóbulos inferiores. Focos nodulares escleróticos en el cuerpo vertebral T9, el mayor de aproximadamente 17 mm y otros similares más pequeños la apófisis transversa derecha de T10 y en el cuerpo vertebral de T11. Alambres de esternotomía continuos.

IMPRESIÓN:
Sin evidencias de tromboembolismo pulmonar. Pequeños nódulos pulmonares izquierdos, de naturaleza indeterminada. Vidrio esmerilado bibasal, inespecífico, puede ser hipoventilatorio o traducir enfermedad pulmonar difusa inicial. Focos escleróticos vertebrales dorsales inferiores, inespecíficos, se sugiere estudiar dirigidamente, pueden corresponder a implantes secundarios. Pequeña adenopatía hiliar derecha, inespecífica. Ateromatosis aórtica.